Informe de TC de tórax
Hallazgos: Árbol traqueo-bronquial principal permeable. Foco de consolidación nodular en el segmento apical del lóbulo superior derecho de 16 mm (imagen 31). Numerosos nódulos sólidos mal delimitados bilaterales, algunos de ellos con halo en vidrio esmerilado, de distribución al azar pero más confluentes en los lóbulos inferiores, los de mayor tamaño de 4 mm en los segmentos apicales de ambos lóbulos inferiores (imagen 95 y 118, a izquierda y derecha respectivamente). Pequeños focos de condensación en los segmentos basal medial y posterior del lóbulo inferior derecho. No se observa derrame pleural ni neumotórax. Corazón de tamaño normal. No se observa derrame pericárdico. Como variante se observa origen bovino de la carótida común izquierda. Resto de grandes vasos mediastínicos de trayecto y calibre conservados. Ateromatosis aórtica hipodensa. No se observa linfonodos mediastínicos ni hiliares aumentados de tamaño. No se observa lesiones óseas traumáticas ni destructivas. Cambios degenerativos de la columna dorso lumbar.
Impresión diagnóstica: Nódulos pulmonares bilaterales y focos nodulares de condensación, que por sus características impresionan de origen inflamatorio-infeccioso, en el contexto. No se puede descartar por completo compromiso secundario, se sugiere control precoz (4-6 semanas). Ateromatosis aórtica.